TC DE TÓRAX

DESCRIPCIÓN DE HALLAZGOS:
Tráquea y bronquios principales permeables. Algunas bronquiectasias en lóbulo medio y lóbulos inferiores. No se observa focos de condensación. Engrosamiento de las paredes bronquiales asociada densidades nodulares centrolobulillares con distribución en árbol en brote en lóbulo medio y lóbulo inferior derecho, ya visibles en examen previo. Escasas opacidades reticulares periféricas pulmonares bilaterales asociadas a densidades irregulares y algunas bronquiolectasias por tracción, que no han variado significativamente. No se observa panalización. No se observa derrame pleural ni neumotórax. Grandes vasos mediastínicos de trayecto y calibre normal, con placas de ateroma calcificadas parietales aórticas. Corazón de tamaño normal. Calcificaciones en arterias coronarias. Linfonodos mediastínicos subaórticos, paratraqueales inferiores derechos y subcarinales de hasta 10 mm. Pequeña hernia hiatal por deslizamiento.

IMPRESIÓN:
Signos inflamatorios bronquiales en lóbulo medio y lóbulo inferior derecho sin variaciones significativas. Linfonodos mediastínicos levemente aumentados de tamaño. Ateromatosis cálcica aórtica y de arterias coronarias.